Descripción de hallazgos:
Vía aérea central permeable. Signos de lobectomía superior izquierda. No se observa focos de condensación. Nódulos pulmonares sólidos de 4 mm en el segmento basal anterior del lóbulo inferior derecho (254), en el segmento anterior del lóbulo superior derecho (177) y en el segmento basal anterior del lóbulo inferior izquierdo (imagen 151), todos sin cambios. No han aparecido nuevos nódulos. No se observa derrame pleural. Grandes vasos mediastínicos permeables y de calibre normal. Corazón de tamaño conservado. No se observa derrame pericárdico ni adenopatías. Reservorio de quimioterapia en el tejido subcutáneo pectoral derecho, con extremo de catéter en vena cava superior. Sin lesiones óseas de carácter agresivo.

Impresión:
Estabilidad de los nódulos pulmonares bilaterales.